HALLAZGOS: Árbol tráqueo-bronquial principal permeable. Grandes vasos mediastínicos de trayecto y calibre normal. Pequeña placa calcificada en el arco aortico. Pulmones bien insuflados, sin sombras de condensación. Nódulo paracisural de 5 mm en el segmento superior del lobulo inferior izquierdo, con aspecto de linfonodo intrapulmonar. Nódulo de 3 mm en el lobulo superior derecho, de 5 mm en el lobulo medio y de 4 mm en el lobulo inferior izquierdo, todos de naturaleza indeterminada. No se observa derrame pleural. No se observa linfonodos mediastínicos aumentados de tamaño. Corazón de tamaño normal. Moderada distensión del esófago, con su gas y liquido en su lumen Nódulo hipodenso de 8 mm en el lobulo tiroídeo derecho.
IMPRESIÓN DIAGNÓSTICA: Pequeños nódulos pulmonares de naturaleza indeterminada. Nodulo tiroideo.